TC de tórax

Descripción de hallazgos:
Árbol tráqueo-bronquial principal permeable. Grandes vasos mediastínicos de trayecto y calibre normal. Pulmones bien insuflados, sin imágenes de condensación. Opacidad focal de 9 mm de diámetro en el segmento superior del lóbulo inferior izquierdo. Nódulo de 3 mm en segmento apical del lóbulo superior derecho, sin cambios respecto a examen previo. Pequeñas opacidades centrolobulillares mal definidas en segmento superior del lóbulo inferior derecho. No se observa derrame pleural. Adenopatía mediastínica retrocrural de 20mm de diámetro máximo, que ha aumentado con respecto a examen previo (12 mm) Adenopatía mediastínica posterior de 18 mm, de menor tamaño que en examen previo (26 mm) Corazón de tamaño normal.

Impresión:
Opacidad focal en el lóbulo inferior izquierdo y densidades centrolobulillares en el lóbulo inferior derecho, posiblemente de naturaleza inflamatoria/infecciosa. Pequeño nódulo pulmonar del LSD sin cambios respecto a examen previo. Adenopatía retrocrural de mayor tamaño y adenopatía mediastinica posterior de menor tamaño que en examen previo.